Informe de TC de tórax
Descripción de hallazgos: Se logra adecuado contraste a nivel de arteria pulmonar y ramas segmentarias. No se observan defectos de llene sugerentes de trombos. Arteria pulmonar a nivel de la bifurcación de calibre normal, mide 27 mm de diámetro. Cámaras cardiacas de tamaño normal, sin desviación de septo y con relación VD/VI menor a 1. Árbol tráqueo-bronquial principal permeable. Grandes vasos mediastínicos de trayecto y calibre normal. Pulmones hipoinsuflados, sin imágenes de condensación ni nódulos. Atelectasias subsegmentarias bibasales. Leve derrame pleural bilateral. Conglomerados adenopaticos retroperitoneales
Impresión: Examen sin evidencias para tromboembolismo pulmonar. Leve derrame pleural bilateral, asociado a focos de condensación atelectásicos. Conglomerados adenopáticos retroperitonealesprobablemente en el contexto un síndrome linfoproliferativo